Informe de TC de tórax

Hallazgos:
El árbol traqueo bronquial principal se observa permeable. Estructuras vasculares mediastínicas sin alteraciones, salvo algunas placas calcificadas en las paredes aórticas. Cámaras cardíacas de tamaño normal. Calcificaciones en arteria coronaria descendente anterior. Nódulo periférico adosado a la superficie pleural de aproximadamente 5 mm de diámetro en el segmento posterior del lóbulo superior derecho. Engrosamiento nodular de una rama arterial del segmento lingular inferior ¿lesión endovascular? No se observan linfonodos mediastínicos aumentados de tamaño. Tenues densidades reticulares intralobulillares en la cortical de ambos lobulos inferiores, con algunas bronquiolectasias por tracción, las que sugieren fenómenos de fibrosis cortical.

Impresión:
Pequeño nódulo de naturaleza indeterminada en el lóbulo superior derecho. Engrosamiento nodular de rama arterial lingular inferior ¿lesión endovascular? Signos de fibrosis cortical en ambos pulmones, de extensión leve. Ateromatosis cálcica aórtica y coronaria.